TC de tórax
Descripción de hallazgos: Árbol traqueobronquial principal permeable. Pulmones adecuadamente insuflados, sin imágenes de condensación ni nódulos de aspecto sospechoso. Superficies pleurales y pericardio sin alteraciones. Corazón de tamaño normal. Grandes vasos mediastínicos de calibre y trayecto conservados. No se observan linfonodos mediastínicos aumentados de tamaño. Esqueleto torácico sin lesiones traumáticas ni destructivas. No se observan hematomas en las partes blandas torácicas. Marcada disminución difusa de la densidad hepática.
Impresión: Examen sin hallazgos de significado patológico en el tórax. Esteatosis hepática.